Tomografía computada de tórax
Hallazgos: Árbol traqueo-bronquial principal permeable. Pulmones adecuadamente insuflados, sin imágenes de condensación ni nódulos sospechosos. Nódulo calcificado en segmento basal posterior del lóbulo inferior izquierdo (imagen 280), benigno. Superficies pleurales y pericardio sin alteraciones. Corazón de tamaño normal. Vena levocardinal que conecta una vena cava superior izquierda con las venas de drenaje del lóbulo superior izquierdo y luego a través de la vena pulmonar superior izquierda también con la aurícula izquierda. Restantes grandes vasos mediastínicos de calibre y trayecto normales. Algunas finas placas ateromatosas calcificadas en aorta. No se observan linfonodos mediastínicos aumentados de tamaño. Esqueleto torácico sin lesiones.
Impresión: Examen sin evidencia diseminación de primario conocido en el tórax. Leve ateromatosis aórtica. Resto del examen sin cambios.